Informe de TC de tórax
Hallazgos: Parénquima pulmonar sin imágenes de condensación. Opacidad nodular alargada de 11 mm en el segmento anterior de LSI (imagen 43). Opacidades reticulares intralobulillares de predominio peribroncovascular y periféricas con gradiente ápico-basal, asociado a la presencia de bronquiolectasias por tracción y algunas opacidades en vidrio esmerilado, con aumento del compromiso respecto examen previo, especialmente en los lóbulos inferiores. No se observan fenómenos de panalización. Algunas imágenes puntiformes calcificadas hacia los segmentos bibasales. Corazón de tamaño normal. Moderado derrame pericárdico con densidad cercana al agua, de hasta 23 mm de espesor hacia la pared libre del ventrículo izquierdo. Gruesas calcificaciones en el anillo valvular mitral. Tronco de la arteria pulmonar de calibre normal. Restantes grandes vasos mediastínicos son de trayecto y calibre normales. Ateromatosis calcificada de la aorta torácica, sus ramas coronarias y troncos supraaórticos, con disminución de calibre de al menos un 75% del diámetro del lumen del origen de la arteria subclavia izquierda, presente en tomografía previa. Algunos linfonodos mediastínicos menores de 10 mm. No se observa derrame pleural. Esqueleto torácico sin lesiones óseas destructivas. Pequeñas calcificaciones en el cuerpo pancreático.
Impresión: Enfermedad pulmonar difusa fibrótica, posiblemente en contexto enfermedad de base, con leve progresión respecto a examen previo. Ateromatosis aortocoronaria con estenosis significativa del origen de la arteria subclavia izquierda. Derrame pericárdico de moderada cuantía.